Informe de TC de tórax
Hallazgos: Ateromatosis parcialmente calcificada del cayado aórtico, aorta descendente y de vasos supraaórticos. Aneurisma sacular supradiafragmático de la aorta, de 38 x 42 mm de diámetro máximo y de 54 mm de extensión craneocaudal, a nivel de cuerpo vertebral T10, sin cambios significativos respecto a estudio de 2018. No se identifica signos de rotura. No se observa otras dilataciones aneurismáticas, flap de disección ni hematoma parietal. Tronco de la arteria pulmonar de 27 mm de diámetro, sin trombos. Corazón de tamaño normal. Calcificaciones del anillo mitral y en arterias coronarias. No se observa derrame pericárdico Linfonodos mediastínicos de tamaño normal. Superficies pleurales sin alteraciones. Árbol traqueo-bronquial principal permeable. No se observa imágenes de condensación ni nódulos pulmonares sospechosos. Cambios degenerativos de la columna dorsal. No se observa lesiones destructivas ni infiltrativas.
Impresión: Control de aneurisma sacular de aorta descendente, sin cambios significativos respecto a estudio de 2018 y sin signos de complicación.